TC de tórax

Descripción de hallazgos:
Árbol tráqueo-bronquial principal permeable. Grandes vasos mediastínicos de trayecto y calibre normal. Pulmones bien insuflados, sin sombras de condensación. Nódulo paracisural derecho. Nódulo de 7 mm en el segmento basal lateral del LII. No se observa derrame pleural. Linfonodo de 8 mm paratraqueal superior derecho Corazón de tamaño normal. No se observa derrame pericardico.

Impresión:
Nódulos pulmonares de naturaleza indeterminada. Linfonodo paratraqueal levemente aumentado de tamaño.